INFORME DE TC DE TÓRAX

HALLAZGOS:
Árbol traqueo-bronquial principal permeable. No se observa focos de condensación ni han aparecido nódulos sospechosos. Leve enfisema pulmonar centrolobulillar que se ha mantenido estable. Bandas atelectásicas en los segmentos anteriores de los lóbulos superiores, lóbulo medio y lóbulo inferior izquierdo, sin variaciones. Superficies pleurales y pericardio sin alteraciones. Corazón de tamaño normal. Stent en arteria DA. Grandes vasos mediastínicos permeables y de calibre conservado, con placas de ateroma parcialmente calcificadas con compromiso de la raíz de la aorta, del arco aórtico, de la aorta descendente, de los troncos supraaórticos y de las arterias coronarias, algunas de ellas con superficie irregular. Pequeño nódulo hipodenso tiroideo izquierdo de 4 mm. No se observa linfonodos mediastínicos aumentados de tamaño. Esqueleto torácico sin lesiones destructivas. Espondilosis dorsal multisegmentaria Reservorio de quimioterapia en región pectoral derecha, con extremo distal de catéter en la unión cavoatrial.

IMPRESIÓN DIAGNÓSTICA:
Control cáncer de colon sin signos de metástasis al tórax. Enfisema pulmonar, estable. Ateromatosis aortocoronaria. Pequeño nódulo tiroideo izquierdo.